Descripción de hallazgos: La extensa masa pulmonar centrada en el LSD conocida, ha disminuido discretamente de tamaño y muestra signos de necrosis central. Mide actualmente 8,1 x 9,1 x 9,8 cm en sus ejes anteroposterior, transverso y cefalocaudal respectivamente. Han disminuido levemente las imágenes de condensación del lóbulo medio y en algo el vidrio esmerilado que margina la lesión, incluso ha reaparecido discreto flujo en ramas de la arteria pulmonar para el lóbulo medio. Persiste el extenso compromiso de las estructuras broncovasculares lobares derechas y de la vena cava superior, con infiltración y estenosis del bronquio fuente derecho y de las ramas para el lóbulo superior ipsilateral. Esta lesión invade la pleura parietal y mediastínica, estenosa e infiltra la arteria pulmonar derecha determinando flujo filiforme. Rodea la aorta ascendente con similar compromiso circunferencial respecto al estudio previo, al igual que la vena pulmonar superior derecha. Hacia la región apical existe destrucción de la pared torácica, con infiltración y destrucción de la primera y segunda costilla, extendiéndose hacia el espacio supraclavicular. El compromiso de los arcos costales cuarto y quinto anteriores izquierdos, no presentan cambios. En este estudio no dirigido, aparentemente se han resuelto los trombos descritos previamente. Tronco pulmonar de similar calibre, mide 29 mm. Aumento del derrame pleural derecho, siendo actualmente moderado. Resolución del derrame pleural izquierdo y aún se observa mínimo líquido pericárdico. Algunas de las adenopatías mediastínicas e hiliares bilaterales se observan de menor tamaño y con centro hipodenso. Reservorio en hemitórax derecho con extremo distal en vena subclavia izquierda. Se han retirado los drenajes pleurales y pericárdicos. Resto sin cambios significativos.
Impresión diagnóstica: Control de masa neoplásica pulmonar derecha conocida que muestra discreto menor tamaño y signos de necrosis central, con similar compromiso broncovascular y leve mayor invasión por contiguidad respecto a estudio previo. Moderado derrame pleural derecho, mayor que en examen previo. Se ha resuelto el derrame pleural izquierdo y pericárdico. Estenosis filiforme extrínseca de la arteria pulmonar derecha, sin cambios significativos. En este estudio no dirigido ya no se observan los múltiples trombos en ramas de la arteria pulmonar.